HALLAZGOS:
Tráquea y bronquios principales permeables. En el parénquima pulmonar persisten numerosos nódulos no calcificados que presentan similar tamaño, distribución y demás características que en el estudio previo. En particular los dos ubicados en el lóbulo inferior derecho, de 4 y 5 mm (imágenes 7 y 16) Persisten enfisema centroacinar moderado. No se observa derrame pleural. Corazón y grandes vasos mediastínicos de tamaño normal. Ateromatosis aorto-coronaria. No se observa adenopatías mediastínicas. Pequeñas hernias diafragmáticas póstero-laterales con contenido adiposo, sin cambios. El cuerpo esternal ha sido resecado. Fractura por aplastamiento de cuerpos vertebrales de T5 y T7. Signos de fractura antigua en arcos anteriores de la 9ª a 11va costilla derecha y posteriores 6ta 7ma 8va y 11 costilla izquierda.

IMPRESIÓN DIAGNÓSTICA:
Control de tumor esternal, con cambios post quirúrgicos. Nódulos pulmonares, estables desde el año 2008. Moderado enfisema pulmonar, sin variaciones respecto a control previo. Signos de fractura por aplastamiento de cuerpos vertebrales de T5 y T7